Tomografía computada de tórax
Descripción de hallazgos: Árbol traqueo-bronquial principal permeable. Pulmones adecuadamente insuflados, sin imágenes de nódulos. No se observa neumotórax ni focos de condensación Opacidades en vidrio esmerilado en el lóbulo inferior izquierdo, con distribución periférica y parcheada. Superficies pleurales y pericardio sin alteraciones. Corazón de tamaño normal. Grandes vasos mediastínicos de trayecto y calibre normales. No se observan linfonodos mediastínicos aumentados de tamaño. Esqueleto torácico sin lesiones traumáticas ni infiltrativas evidentes, en especial no se identifican solución de continuidad en costillas izquierdas. Hígado presenta disminución en la atenuación del parénquima.
Impresión: Opacidades en vidrio esmerilado en el lóbulo inferior izquierdo, inespecíficos. Considerar dentro de los diagnósticos diferenciales focos de contusión pulmonar, hemorragia alveolar o fenómenos de hipoinsuflación. Esteatosis hepática